Hallazgos:
Tronco arteria pulmonar de calibre conservado, mide 26 mm. No se identifican defectos de lleno sugerentes de trombos. Aorta torácica de calibre conservado, con similar diámetro de la aorta ascendente que en estudio previo. Placas de ateromatosis mixta en arco aórtico y aorta descendente. Vasos supraaórticos permeables, con algunas placas parietales calcificadas, sin estenosis significativa. Arterias bronquiales que hacen del arco aórtico, con un calibre menor de 2 mm. Corazón de tamaño conservado, ateromatosis coronaria. Derrame pericárdico leve, mayor de estudio previo. Material de sutura de lobectomía superior derecha en hilio y stent traqueo-bronquial in situ. Persisten las bronquiectasias en lóbulo medio y el engrosamiento de las paredes de la difusión. Han aumentado en tamaño y número de las múltiples opacidades nodulares sólidas en vidrio esmerilado de lóbulos inferiores, con modo ejemplo el nódulo sólido ubicado en el segmento basal anterior mide 10 mm (173) antes medía 5 mm (190). Ha aparecido un nódulo pulmonar cavitado en el segmento superior del lóbulo inferior derecho, que mide 12 mm (121). Engrosamiento irregular de los septos, algo mayor que estudio previo. Persisten los pequeños focos de condensación periféricos, sin cambios significativos. No se observa derrame pleural significativo. La masa hiliar derecha conocida ha aumentado de tamaño, actualmente rodea completamente la tráquea a nivel del stent, sin estenosar el lumen, actualmente mide 62 x 60 mm. Han aumentado en número las adenopatías mediastínicas e hiliares. No han aparecido lesiones óseas agresivas en esqueleto torácico. Nódulos tiroideos sin cambios.

Impresión diagnóstica:
Persiste el compromiso inflamatorio-infeccioso peribronquial y de la vía aérea distal, con similar de las imágenes de condensación del lóbulo medio. Aumento de tamaño de los nódulos pulmonares. Nódulo pulmonar cavitado en el lóbulo inferior derecho, no se puede descartar ya secundaria. Masa hiliar de mayor tamaño, actualmente de la tráquea a nivel del stent, sin estenosarla. Derrame pericárdico leve. Ateromatosis aortocoronaria y de vasos supraaórticos. Resto del estudio sin cambios significativos que consignar.